Tomografía computada de tórax

Hallazgos:
Imágenes de enfisema asociado a fibrosis en ambos campos pulmonares, sin variaciones con respecto a tomografía computada previa. Árbol traqueobronquial permeable. Calcificaciones parietales aorticas y coronarias. El tronco de la arteria pulmonar se observa de calibre dentro de rangos normales (2,8 cm.). Corazón de tamaño normal. Linfonodos mediastínicos discretamente aumentados de tamaño, sin cambios con respecto a tomografía computada previa.

Impresión diagnóstica:
Enfisema asociado a fibrosis pulmonar, sin cambios con respecto a examen previo.